Tomografía computada de tórax

Hallazgos:
Árbol traqueo-bronquial principal permeable. Opacidades en vidrio esmerilado en segmento medial del lóbulo medio, periferia del lingular y en ambas bases pulmonares, de predominio a derecha, a este último nivel se observan a lo menos cuatro focos de hasta 30 mm. Corazón de tamaño normal. Grandes vasos mediastínicos de trayecto y calibre normales. No se observan linfonodos mediastínicos aumentados de tamaño. Esqueleto torácico sin lesiones.

Impresión:
Opacidades bilaterales en vidrio esmerilado, de predominio bi basal mayores a derecha. Correlacionar con clínica.